TOMOGRAFÍA COMPUTADA DE TÓRAX

HALLAZGOS:
Arbol traqueobronquial principal permeable. Tres nódulos pulmonares calcificados en lóbulo superior izquierdo, con aspecto de granulomas. No observo nódulos pulmonares sospechosos. No observo adenopatías mediastínicas. La aorta y la arteria pulmonar son de calibre normal, calcificaciones en el arco y en las arterias coronarias. Corazón de tamaño normal. No observo derrames pleural ni pericárdico. Vía venosa subclavia izquierda con extremo distal en vena cava superior. Hernia hiatal.

IMPRESIÓN DIAGNÓSTICA:
Sin hallazgos sugerentes de extensión intratorácica de su enfermedad de base.